HALLAZGOS: Tráquea y bronquios principales permeables. Cisura accesoria dependiente del lóbulo inferior derecho. Enfisema paraseptal bilateral leve, de predominio en lóbulos superiores, asociado a bullas de hasta 14 mm de diámetro. Opacidades centrolobulillares en vidrio esmerilado de predominio lóbulos superiores, consistente con bronquiolitis respiratoria. Cicatriz parenquimatosa lineal retráctil con calcificaciones en lóbulo superior derecho. No se identifican focos de condensación. No se identifica derrame pleural ni pericárdico. Corazón de tamaño conservado. Grandes vasos mediastínicos permeables y de calibre conservado. No se identifican linfonodos mediastínicos, hiliares ni axilares aumentados de tamaño. No se observan lesiones óseas de aspecto traumático ni infiltrativo.
IMPRESIÓN DIAGNÓSTICA: Enfisema leve asociado a signos de bronquiolitis respiratoria, entidades vinculadas al hábito tabáquico.